Descripción de hallazgos: Árbol traqueo-bronquial principal permeable, con secreciones en bronquio fuente derecho. Parénquima pulmonar sin imágenes de condensación ni nódulos mayores de 4 mm. En el segmento anterior del LSD, se observa trayecto en vidrio esmerilado periférico, de leve mayor tamaño que en examen previo. En el presente control persiste mínimo neumotórax derecho. Ha aparecido leve derrame pleural derecho, asociado a atelectasia parcial de los lóbulos inferiores. Corazón de tamaño normal. No se observa derrame pericárdico. Se observa defectos de llene y dilatación en las arterias pulmonares para los segmentos lateral y medial del LM y para el segmento anteromedial del LII, en este estudio no angiográfico. El tronco de la arteria pulmonar mide 23 mm, sin signos de sobrecarga ventricular derecha. No se observan linfonodos mediastínicos aumentados de tamaño. Fractura antigua del extremo distal de la clavícula izquierda, no consolidada. Persiste mínimo enfisema de partes blandas torácico anterior derecho. Catéter central derecho con extremo distal en vena cava superior.
Impresión: Tromboembolismo pulmonar segmentario bilateral según lo descrito, sin signos de sobrecarga ventricular. Ha aparecido leve derrame pleural derecho. Mínimo neumotórax derecho, sin cambios.